TC de tórax

Hallazgos:
Masa de aspecto neoplásico en el lóbulo inferior derecho que mide 7,9 x 6,5 x 5,3 cm, que sobrepasa el límite de la cisura comprometiendo el lóbulo medio. Sus contornos son lobulados, estructura heterogénea sin contraste y con una excavación área central de 9 mm. En la región medial la lesión se relaciona con el bronquio para el lóbulo inferior y el lóbulo medio, este último disminuido de calibre, con signos sugerentes de invasión. El bronquio del segmento lateral del LM se visualiza ocupado con secreciones. En la periferia la masa se ubica a 1 cm de la pleura. Nódulo subpleural de 12 mm en el lóbulo inferior derecho (imagen 237). Enfisema pulmonar de predominio centrolobulillar severo. Pleura normal. Aorta de trayecto y calibre conservado. Aterosclerosis aórtica y coronaria. Arteria pulmonar de calibre normal. Corazón normal. Linfonodos hiliares y mediastínicos de tamaño normal. Estructura ósea sin lesiones.

Impresión diagnóstica:
Masa pulmonar derecha de aspecto neoplásico con signos sospechosos de invasión del bronquio del lóbulo medio. Enfisema pulmonar severo. Aterosclerosis aórtica y coronaria.